Hallazgos: Se obtiene contraste adecuado de la arteria pulmonar y sus ramas. Tronco de la arteria pulmonar de calibre normal. Defectos de llene parcialmente oclusivos en arteria interlobar derecha, extendiendose a ramas subsegmentarias, arteria lingular y arteria interlobar izquierda con extensión a rama del segmento superior y segmentos basales. Tambien se observa defectos parcialmente oclusivos en ramas segmentarias aisladas de ambos lobulos superiores. Cámaras cardiacas de tamaño normal. Relación VD/VI menor a 1. Árbol tráqueo-bronquial principal permeable. Foco de condensación periferico en el segmento lingular. Bandas atelectasicas subsegmentarios en ambos lobulos inferiores. No se observa derrame pleural. No se observa linfonodos mediastínicos aumentados de tamaño.
Impresión: Tromboembolismo pulmonar bilateral, sin signos de sobrecarga ventricular derecha.